Antecedentes:
Control post VTC izquierda. Derrame pleural y neumonía. Se compara con examen previo del 22/05/2019.

Hallazgos:
Árbol traqueo-bronquial principal permeable. Resolución completa de los focos de condensación y opacidades en vidrio esmerilado bilaterales. Atelectasia de aspecto cicatricial en el segmento basal posterior del lóbulo inferior izquierdo, en relación a material de sutura. Se ha resuelto el derrame pleural izquierdo. Actualmente no se observa derrame pleural ni neumotórax. Corazón de tamaño normal. Grandes vasos mediastínicos de calibre y trayecto normal. No se observan linfonodos mediastínicos aumentado de tamaño. Esqueleto torácico sin lesiones de aspecto agresivo. Escaso tejido tímico en mediastino anterior, posiblemente hiperplasia.

Impresión diagnóstica:
Resolución completa de los focos de condensación y del vidrio esmerilado bilaterales, como también del derrame pleural izquierdo. Atelectasia basal izquierda.